Informe de TC de tórax
Descripción de hallazgos: Nódulo periférico de 6 mm. de diámetro en el segmento posterior del lóbulo superior derecho sin cambios con respecto a examen previo. Pequeño nódulo de 3 mm. de diámetro en el segmento basal lateral del lóbulo inferior derecho que ya estaba presente en Tomografías previas y respecto de los cuales no presenta variación. El árbol traqueo bronquial principal se observa permeable. Las estructuras vasculares mediastínicas no presentan alteraciones. No se observa linfonodos mediastínicos aumentados de tamaño.
Impresión: Pequeños nódulos pulmonares estables en tamaño.